Informe de TC de tórax

Hallazgos:
Cáncer de recto operado en octubre de 2018, quimio y radioterapia preoperatoria. Se cuenta con examen de julio de 2019 para comparar. Hallazgos. Vía aérea principal permeable. No se observa focos de condensación ni nódulos pulmonares. Muy tenues opacidades en vidrio esmerilado peribroncovasculares en el lóbulo inferior derecho. Nódulo calcificado del segmento basal posterior del lóbulo inferior derecho, benigno. No se identificó derrame pleural ni adenopatías. Grandes vasos mediastínicos permeables. Corazón de tamaño normal, no se observa derrame pericárdico. Sin lesiones óseas de carácter agresivo.

Impresión:
Sin evidencia de diseminación secundaria. Tenues opacidades en vidrio esmerilado en el lóbulo inferior derecho, que pueden ser de origen inflamatorio.